Hallazgos: Árbol traqueo-bronquial principal permeable. Pulmones adecuadamente insuflados, sin imágenes de condensación ni nódulos sospechosos. Opacidades reticulares periféricas en zonas declive, que desaparecen en prono, probablemente en contexto de hipoventilación. Superficies pleurales y pericardio sin alteraciones. Corazón de tamaño normal. Leve enfisema paraseptal. Grandes vasos mediastínicos de trayecto y calibre normales. No se observan linfonodos mediastínicos aumentados de tamaño. Esqueleto torácico sin lesiones traumáticas ni infiltrativas evidentes. Esófago dilatado con contenido.
Impresión: Examen sin hallazgos de significado patológico.